Tomografía computada de tórax

Hallazgos:
Examen parcialmente limitado por artefacto de movimiento respiratorio. Árbol traqueo-bronquial principal permeable. Secreciones bronquiales en ambos bronquios fuentes. Pulmones adecuadamente insuflados. Han aparecido pequeños focos de condensación y opacidades en vidrio esmerilado en todos los lóbulos pulmonares, con prodominio en el lóbulo medio y lóbulo superior derecho, con distribución perobroncovascular y escasos periféricos. . Leve enfisema paraseptal y bula apical izquierda, sin variaciones significativas. Derrame pleural bilateral de moderada cuantía, mayor a izquierda, con atelectasia pasiva que compromete al menos el 50% de ambos lóbulos inferiores. No se observa signos de loculación. Superficies pleurales y pericardio sin alteraciones. Dilatación del ventrículo izquierdo con adelgalzamiento del miocardio y dilatación aneurismática del ápex, sin cambios. Stent coronarios. Grandes vasos mediastínicos de trayecto y calibre conservados. Ateromatosis aortica, coronoria y en troncos supra-aorticos. No han aparecido linfonodos mediastínicos aumentados de tamaño. Se ha instalado catéter venoso central de inserción periférica derecha con extremo distal en vena cava superior. Sonda digestiva con extremo distal en estómago.

Impresión diagnóstica:
Focos de condensación y opacidades en vidrio esmerilado bilaterales, con mayor predominio en el campo pulmonar derecho, compatibles con proceso inflamatorio-infeccioso. Atelectasias pasivas en ambos lóbulos inferiores. Moderado derrame pleural bilateral, mayor a izquierda.